Descripción de hallazgos:
Aorta torácica de calibre y trayecto conservados, con escasas placas marginales parcialmente calcificadas parietales. No se identifica áreas de estenosis ni imágenes sugerentes de disección, hematoma intramural o formaciones aneurismáticas. Troncos supra-aórticos, tronco celíaco, arteria mesentérica superior y arterias renales de calibre normal, permeables en sus orígenes. El origen de las arterias coronarias es normal, permeable. No se observa defectos de llene en el árbol arterial pulmonar compatibles con trombos. Tronco de la arteria pulmonar de 25 mm de diámetro. Corazón de tamaño normal. No hay evidencia de derrame pericárdico. No se observa linfonodos mediastínicos aumentados de tamaño. Vía aérea principal permeable. Tenues opacidades en vidrio esmerilado subpleurales en regiones posteriores, posiblemente secundarias a hipoventilación. Atelectasias subsegmentarias bibasales. No se observa focos de condensación, nódulos pulmonares mayores de 6 mm ni derrame pleural. Esqueleto torácico sin lesiones traumáticas ni infiltrativas evidentes. Pequeño aneurisma sacular parcialmente calcificado de 8 mm en la arteria esplénica, sin signos de complicación. Muy pequeña hernia hiatal por deslizamiento.

Impresión:
AngioTC de tórax sin evidencias de síndrome aórtico agudo. Ateromatosis aórtica. Pequeña hernia hiatal.